Tomografía computada de tórax

Hallazgos:
Pequeño nódulo del segmento anterior del lóbulo superior derecho ( no mayor de 3 mm de diámetro), sin cambios. El foco de condensación del lóbulo medio ha disminuido de tamaño, persistiendo una banda densa residual con algunas bronquiectasias varicosas y cilíndricas a ese nivel. No han aparecido otros nódulos pulmonares. El árbol traqueobronquial principal se observa permeable. Las estructuras vasculares mediastínicas no presentan alteraciones salvo algunas placas ateromatosas cálcicas en las paredes aórticas. Cámaras cardíacas de tamaño normal. Los linfonodos mediastínicos paratraqueales han disminuido de tamaño.